Hallazgos: Mediante la inyección de contraste se obtuvo adecuado contraste de la arteria pulmonar y sus ramas, el tronco de la arteria pulmonar dilatado hasta 33 mm. Ramas intrapulmonares valorables hasta el nivel segmentario permeables. Tráquea y bronquios principales permeables, leve cantidad de secreción en el aspecto lateral derecho de la traquea. En el lóbulo inferior izquierdo se observan algunos bronquios ocupados con secreciones. Atelectasia pasiva de la porción más dependiente del lóbulo superior izquierdo por moderado a severo derrame pleural izquierdo. En relación al lóbulo inferior izquierdo se observa parénquima hipodenso e incompletamente colapsado, lo que sugiere infiltrado pulmonar subyacente, que pudiera corresponder a foco de condensación o masa pulmonar. Múltiples bandas parenquimatosas densas, posiblemente cicatriciales en el lóbulo inferior derecho. Corazón levemente aumentado de tamaño. Calcificaciones finas en el plano valvular mitral y aórtico. Aorta torácica de calibre normal, con extenso compromiso ateromatoso. Derrame pericárdico laminar. A nivel mediastínico se observa linfonodo aumentado de tamaño en ubicación paratraqueal inferior, de hasta 12 mm de diámetro menor.
Impresión: Sin evidencias de tromboembolismo pulmonar actual. Moderado a severo derrame pleural izquierdo. Atelectasia incompleta del lóbulo inferior izquierdo ¿foco de condensación? ¿masa pulmonar? Derrame pericárdico laminar.